Informe de TC de tórax
Hallazgos: Árbol traqueo-bronquial permeable, con engrosamiento de bronquios principales y lobares, asociado a áreas de impactación mucosa distal principalmente en lóbulo medio y língula. Bronquiectasias cilíndricas en lóbulo medio. Han disminuido los focos de condensación en los lóbulos inferiores. Persisten opacidades nodulares centrolobulilares y de morfología en árbol en brote ubicados en el lóbulo superior derecho, lóbulo medio, língula y lóbulo inferior izquierdo, predominando en lóbulo medio y língula y pequeño foco de condensación en el segmento medial del lóbulo medio. Opacidades nodulares de 8 mm en el segmento superior del lóbulo inferior derecho (imagen 180) y 5 mm en el segmento lingular (imagen 181). Superficies pleurales y pericardio sin alteraciones. Corazón de tamaño normal. La aorta ascendente mide 43 mm. Restantes grandes vasos mediastínicos de trayecto y calibre normales. No se observan linfonodos mediastínicos aumentados de tamaño. Esqueleto torácico sin lesiones infiltrativas. Nódulo hepático izquierdo de 20 mm hipodenso, de aspecto quístico.
Impresión: Pequeño foco de condensación del lóbulo medio y signos de bronquiolitis infecciosa bilateral. Entre las etiologías considerar micobacterias. Disminución de los pequeños focos de condensación de los lóbulos inferiores. Dilatación de la aorta ascendente.